Hallazgos:
Árbol traqueo bronquial principal permeable. Extensas áreas de patrón reticular y opacidades en vidrio esmerilado asociado a panalización con bronquiectasias y bronquiolectasias por tracción con un gradiente apico-basal. En el eje axial es de predominio subpleural y periférico. Impresiona con leve aumento del compromiso fibrótico respecto al examen anterior. Leve enfisema paraseptal apical bilateral. No se observan zona de atrapamiento aéreo. Superficies pleurales sin alteraciones. No se observa derrame pleural. Grandes vasos mediastínicos de calibre normal. Corazón de tamaño normal. Pericardio sin alteraciones. Se observan múltiples linfonodos mediastínicos, todos menores a 1 cm en su eje menor. Estructuras óseas sin alteraciones.

Impresión:
Enfermedad pulmonar intersticial con fibrosis secundaria a colagenopatía con leve progresión respecto a examen del día 17/10/12. Leve enfisema paraseptal bilateral sin cambios respecto a examen previo.